Hallazgos: Vía aérea principal permeable. No se observan focos de condensación ni nódulos de carácter sospechoso. Linfonodos intrapulmonares, el mayor en el lóbulo inferior derecho, que ya estaban presentes en tomografía de abdomen de 2014. Banda atelectásica cicatricial en el segmento medial del lóbulo medio. Pequeñas placas pleuralesl calcificadas derechas. Corazón de tamaño normal. Pericardio sin alteraciones. Grandes vasos mediastínicos de trayecto y calibre conservado. Linfonodos mediastínicos e hiliares derechos calcificados. No se observa adenopatías. Esqueleto torácico sin lesiones traumáticas o infiltrativas. Espondilosis dorsal. Hernia hiatal por deslizamiento.
Impresión: Sin evidencias de diseminación secundaria. Hernia hiatal.